Informe de TC de tórax

Hallazgos:
Árbol traqueo bronquial principal permeable. Corazón de tamaño normal. No se identifica derrame pericardico. Aorta y troncos supraaórticos principales permeables, de calibre normal. No se identifican adenopatías mediastínicas. Extenso enfisema centro acinar y paraseptal difuso bilateral, mayor hacia los ápices. Pequeños granulomas sin cambios No se identifica derrame pleural ni neumotórax.

Impresión diagnóstica:
Extenso enfisema centroacinar y paraseptal bilateral.